Informe de TC de tórax

Hallazgos:
Tráquea y bronquios principales permeables. Estructuras vasculares mediastínicas de trayecto y calibre normales. Escasas placas calcificadas en las paredes aórticas. No se observa linfonodos mediastínicos aumentados de tamaño. Prótesis valvular mitral. Discreto crecimiento den aurícula izquierda. Derrame pleural bilateral de leve a moderada cuantía, mayor a izquierda. Atelectasia pasiva en lóbulos inferiores. No se observa foco de condensación pulmonar. Sonda transesofágica avanzada hasta estómago.